Informe de TC de tórax
Hallazgos: Artefacto de movimiento respiratorio. Árbol tráqueo bronquial principal permeable con tubo endotraqueal bien posicionado a 33 mm de la carina. Algunas opacidades en vidrio esmerilado en el lóbulo superior derecho. Derrame pleural bilateral, moderado derecha y leve a izquierda, asociado a atelectasia de los lóbulos inferiores. Nódulo calcificado en el lóbulo medio, benigno. Corazón aumentado de tamaño, principalmente por crecimiento de las aurículas, no se observa derrame pericárdico. Sonda marcapasos con extremo distal en VD. Vasos mediastínicos de trayecto y calibre normal, con calcificaciones parietales aórticas y en troncos supraaórticos. Catéter yugular derecho con su extremo distal en vena cava superior. Catéter subclavio izquierdo con su extremo distal también en vena cava superior. No se observan linfonodos aumentados de tamaño. Sonda trans-esofágica con su extremo distal infra-diafragmático. No se observa lesiones óseas destructivas. Espondilosis dorsal. Secuelas traumáticas en arcos costales anteriores derechos. Pequeños nódulos hipodensos tiroideos bilaterales.
Impresión: Derrame pleural bilateral asociado a atelectasias bibasales. Algunas opacidades en vidrio esmerilado en lóbulo superior derecho, inespecíficas. Cardiomegalia. Nódulos tiroideos.